HALLAZGOS:
Adecuado contraste de arteria pulmonar y ramas segmentarias. No se observan defectos de llene sugerentes de trombos. Arteria pulmonar de calibre normal, mide 18 mm a nivel del tronco. Cámaras cardiacas de tamaño normal, sin desviación de septo y con relación VD/VI menor a 1. Árbol tráqueo bronquial principal permeable. Aorta y troncos supraaórticos de calibre normal. Pulmones bien insuflados, sin imágenes de condensación. No se observa derrame pleural ni neumotórax. No se observa linfonodos mediastínicos aumentados de tamaño.

IMPRESIÓN:
Examen sin evidencias de tromboembolismo pulmonar.